Tomografía computada de tórax
Hallazgos: Vía aérea principal permeable, con algunas imágenes de impactación mucosa en el lumen. No se observan imágenes de condensación. Áreas de engrosamiento pleural en los vértices pulmonares asociadas de aspecto cicatricial. Enfisema centrolobulillar y paraseptal de predominio en lóbulos superiores. Opacidades reticulares de predominio periférico y basal, asociado a bronquiectasias y bronquiolectasias por tracción y escasa panalización. En la periferia del segmento basal posterior del lóbulo inferior izquierdo se identifica una opacidad mal delimitada de 12 mm y otras similares de menor tamaño en el mismo lóbulo. Algunas imágenes nodulares pulmonares bilaterales menores de 4 mm. No se observa derrame pleural ni neumotórax. Grandes vasos de trayecto conservado, con extensas placas de ateroma en aorta y ramas principales. Corazón de tamaño normal, con calcificaciones en las arterias coronarias. No se observan linfonodos mediastínicos aumentados de tamaño. Imágenes quísticas renales izquierdas, la mayor de aproximadamente 25 mm. Colelitiasis.
Impresión: Enfisema pulmonar asociado a fibrosis. Opacidades pulmonares en lobulo inferior izquierdo, inespecificas, que pueden ser de origen inflamatorio o neoplasico, por lo que se sugiere controlar. Extensa ateromatosis cálcica de aorta, troncos principales y arterias coronarias. Colelitiasis. Imágenes quísticas renales izquierdas.